HALLAZGOS: Árbol traqueo-bronquial principal permeable. Impactaciones mucosas en bronquios del segmento lateral del lóbulo medio y anterior del lóbulo superior derecho. Pulmones sin imágenes de condensación. Pequeño nódulo de 3 mm en el segmento lateral del lóbulo medio (imagen 126). Nódulos calcificados menor de 3 mm, benignos. (Imágenes 169, 192). Superficies pleurales y pericardio sin alteraciones. Corazón de tamaño normal. Grandes vasos mediastínicos de trayecto y calibre normales. No se observa linfonodos mediastínicos aumentados de tamaño. Esqueleto torácico sin lesiones. Pequeño nódulo hipodenso tiroideo izquierdo de 8 mm.
IMPRESIÓN: Pequeño nódulo pulmonar del lóbulo medio de naturaleza indeterminada. Pequeño nódulo tiroideo izquierdo.